INFORME DE TC DE TÓRAX
HALLAZGOS: Tráquea y bronquios principales permeables. Pequeño foco de condensación y de algunos nódulos centrolobulillares en vidrio esmerilado en el segmento superior del lóbulo inferior derecho, que muestran configuración de árbol en brote, asociado a engrosamiento bronquial. No se identifican otros focos de condensación. No se observan nódulos pulmonares sospechosos. Escasos quistes aislados paraseptales de aspecto enfisematoso. Grandes vasos mediastínicos de calibre y trayecto conservado. Superficies pleurales y pericardio sin alteraciones. Corazón tamaño normal. No se observan linfonodos mediastínicos ni axilares aumentados de tamaño. Esqueleto torácico sin lesiones destructivas ni infiltrativas evidentes.
IMPRESIÓN: Signos de bronquiolitis infecciosa, con un pequeño foco de condensación en segmento superior del lóbulo inferior derecho. Quistes paraseptales aislados de aspecto enfisematoso.